Hallazgos:
Tráquea y bronquios principales permeables. Dilatación bronquial aislada en región apical del lóbulo superior derecho. Parénquima pulmonar sin focos de condensación. Pequeño nódulo de 3mm en segmento apical del lóbulo superior derecho . (imagen 116). No se identifican nódulos pulmonares mayores de 4 mm. Pequeño nódulo calcificado subpleural derecho, benigno (Imagen 200). No se aprecia derrame pleural. Pericardio sin alteraciones. Corazón de tamaño normal. Cambios post revascularización miocárdica. Calcificaciones coronarias. Grandes vasos mediastínicos permeables y de calibre conservado. Ateromatosis parcialmente calcificada de la aorta y de sus ramas supraaórticas. Pequeñas adenopatías retrocrurales izquierdas de hasta 8 mm. El resto de los linfonodos mediastínicos de tamaño normal. Suturas metálicas esternales continuas. No se observan lesiones óseas traumáticas ni destructivas. Cambios degenerativos vertebrales cervicales.

Impresión diagnóstica:
Nódulo pulmonar apical derecho, indeterminado en contexto de etapificación Ateromatosis aórtica y coronaria. Pequeñas adenopatías retrocrurales izquierdas.